ANTECEDENTES CLINICOS: Enfermedad pulmonar intersticial difusa. Pulmones de volumen conservado. Ambos presentan densidades corticales en vidrio esmerilado y reticulares intralobulillares, en algunas zonas asociadas a bronquioloectasias por tracción. No se observa panal. La distribución de estas alteraciones tiene una gradiente cráneo cuadal y posterior en ambos pulmones. El árbol tráqueo bronquial principal se observa permeable. Las estructuras vasculares mediastínicas no presentan alteraciones. En mediastino medio se observa algunos linfonodos paratraqueales el mayor de ellos aproximadamente 15 mm de diámetro a nivel del cayado de los ácigos. Placas calcificadas en las paredes aórticas. Calcificaciones en arterias coronarias. Cámaras cardíacas de tamaño normal. Deformidad en cuña de la tercera vertebra dorsal por aplastamiento de su muro anterior y plataforma superior.
IMPRESIÓN DIAGNÓSTICA: Enfermedad pulmonar difusa. Las características y su distribución son sugerentes de una NSIP.